TC de tórax
Descripción de hallazgos: Vía aérea principal permeable, con estenosis severa del bronquio fuente derecho. Leve engrosamiento traqueal subglótico anterolateral izquierdo y posterior. Divertículo traqueal posterior derecho. Engrosamiento peribroncovascular, bilateral. Masa hiliar derecha de 38 x 50 mm en sus diámetros transversal y anteroposterior, respectivamente, con realce heterogéneo, que produce compresión de estructuras vasculares adyacentes e invade el bronquio fuente derecho e intermediario. Secreciones bronquiales derechas, más destacadas para el lóbulo inferior, asociado a atelectasia subpleural y numerosos pequeñas nódulos centrolobulillares, algunos con morfología de árbol en brote. También se observan pequeños nódulos centro lóbuloslobulillares en el lóbulo medio. Signos de enfermedad pulmonar intersticial con hallazgos de fibrosis caracterizado por retículo, bronquiectasias por tracción y panalización, de predominio inferior, asimétrico, mayor en el lado izquierdo. En la regiones apicales se asocian a ocupación del espacio aéreo de subpleural con dilatación bronquial asociada. No se observa derrame pleural. Corazón de tamaño normal. Pericardio sin alteraciones. Aorta de calibre y trayecto conservado, con placas de ateroma calcificadas en aorta ascendente y arco aórtico. Tronco de la arteria pulmonar mide 29 mm. Estenosis de arteria pulmonar derecha por compresión extrínseca. Adenopatías hiliares izquierdas, de hasta 10 mm y la región subcarinal. Esqueleto torácico sin evidencias de lesiones infiltrativas. Espondilosis dorsal. Nódulos suprarrenales bilaterales de 15 x 25 mm a derecha y 10 x 14 mm a izquierda, con realce heterogéneo, significativo con uso de contraste. Lesión focal hepática hipodensa de aspecto quístico.
Impresión: Masa hiliar derecha de aspecto neoplásico. Adenopatías mediastinicas e hiliares izquierdas. Obstrucción de la vía aérea con tapones mucosos y signos de bronquiolitis infecciosa en el lóbulo medio y lóbulo inferior derecho. Signos de enfermedad pulmonar intersticial difusa de patrón consistente con UIP. Nódulos suprarrenales bilaterales que pueden corresponder a metástasis. Se sugiere evaluar en forma dirigida.